Tomografía computada de tórax
Hallazgos: Examen limitado por artefacto de movimiento respiratorio. Tráquea y bronquios fuentes permeables. Tubo traqueal a 42 mm. de la carina. Persiste condensación y atelectasia parcial del lóbulo inferior derecho, región posterior de lóbulos superiores y del todo el lóbulo inferior izquierdo sin variaciones significativas El derrame pleural bilateral tampoco muestra grandes variaciones. No se observa neumotórax. Grandes vasos del mediastino y corazón sin cambios. Linfonodos paratraqueales inferiores derechos, pre-vasculares, subcarinales, paracardíacos derechos y peri-esofágicos aumentados de tamaño hasta 16 mm. en la región paratraqueal inferior derecha. Catéter venoso izquierdo con extremo en vena braquio cefálica izquierda.
Impresión diagnóstica: Moderado derrame pleural bilateral sin cambios. Condensación y atelectasia en los lóbulos inferiores, y escaso en región posterior de lóbulos superiores sin variaciones significativas. Adenopatías mediastínicas.